HALLAZGOS:
Árbol tráqueo-bronquial principal permeable. Pulmones adecuadamente insuflados. Tenue aumento de la densidad de tipo vidrio esmerilado bilateral y algunas opacidades nodulares centrolobulillares periféricas bilaterales. Pequeñas densidades periféricas residuales en lingula y lóbulo inferior derecho, Corazón de tamaño normal. Relacion VD/VI de 1,1. Tronco de la arteria pulmonar de calibre en límite normal (29 mm). Aorta de trayecto y calibre normal. Dilatación de arteria bronquial. En el lóbulo inferior derecho y lóbulo medio se identifica dos pequeños defectos de llene en ramas subsegmentarias. No se observa defecto de llene en arterias pulmonares centrales. Esqueleto torácico sin lesiones.

IMPRESIÓN:
El conjunto de hallazgos descritos son compatibles con TEP crónico. No se observa trombo residual en arterias pulmonares centrales.